Tomografía computada de tórax

Hallazgos:
Examen técnicamente adecuado, con buena opacificación de la arteria pulmonar y sus ramas. No se observan defectos de llene en el árbol arterial pulmonar compatibles con trombos. Tronco de la arteria pulmonar de 27 mm de diámetro. Corazón de tamaño aumentado a expensas de crecimiento de las aurículas. Cámaras cardiacas ventriculares de tamaño conservado, con relación VD/VI < 1. Calcificaciones en el anillo la válvula mitral. Aorta torácica y arteria pulmonar de calibre conservado. Placas ateromatosas calcificadas en el arco aórtico, aorta descendente y abdominal. No se observan linfonodos mediastínicos aumentados de tamaño. Superficies pleurales y pericardio sin alteraciones. Árbol traqueo-bronquial principal permeable. No se identifican imágenes de condensación ni nódulos mayores de 4 mm. Atelectasias subsegmentarias bibasales. Esqueleto torácico sin lesiones traumáticas ni infiltrativas evidentes. Espondilosis dorsal.

Impresión:
Examen sin evidencias de tromboembolismo pulmonar. Cardiomegalia a expensas principalmente de las aurículas Atelectasias subsegmentarias bibasales. Ateromatosis aórtica.